Informe de TC de tórax

Hallazgos:
Árbol traqueo bronquial principal permeable. Engrosamiento difuso de las paredes bronquiales. Secreciones en el lumen de la tráquea y del bronquio fuente derecho. No se observa focos de condensación. En el pulmón derecho, en el segmento lateral del lóbulo medio, se observa un nódulo sólido de 10 mm. En el pulmón izquierdo, segmento apico-posterior del lóbulo superior se observa un nódulo sólido de 16 mm (imagen 87, serie 1), con algunas bandas retráctiles parenquimatosas adyacentes y amputación del bronquiolo de dicho segmento. Pequeños nódulos calcificados derechos, benignos. No se observa derrame pleural ni neumotórax. Pequeñas calcificaciones pleurales derechas. Engrosamiento e irregularidad de la superficie pleural apical bilateral. Enfisema paraseptal y centrolobulillar moderado. Corazón de tamaño normal. Grandes vasos mediastínicos de calibre y trayecto conservados, con placas de ateroma parcialmente calcificadas en aorta y troncos principales, varias de superficie ulcerada. Linfonodos mediastínicos de hasta 10 mm, algunos calcificados. Linfonodos axilares izquierdos aumentados de tamaño de 18 mm. Esqueleto torácico sin lesiones traumáticas ni infiltrativas evidentes.

Impresión:
Nódulos pulmonares bilaterales, el del lóbulo superior izquierdo de aspecto sospechoso y el del lóbulo medio de naturaleza indeterminada. Enfisema pulmonar. Ateromatosis aortica y de vasos principales.